Descripción de hallazgos: Vía aérea central permeable. No se observan focos de condensación ni nódulos sospechosos. Nódulos sólidos subpleurales o poligonales de hasta 4 mm en el segmento superior del lóbulo inferior derecho (imagen 153), en el segmento basal lateral del lóbulo inferior izquierdo (imagen 213) y de 2 mm en segmento inferior de la língula (imagen 174), que pueden corresponder a linfonodos intrapulmonares. Pequeños nódulos calcificados de 2 mm en el segmento apicoposterior de lóbulo superior izquierdo y en el segmento superior del lóbulo inferior derecho (imágenes 80 y117), benignos. Pequeñas calcificaciones perilinfáticas en la periferia del segmento superior del lóbulo inferior derecho (imagen 173), inespecíficas. Superficies pleurales sin alteraciones. Corazón de tamaño normal. No se observa derrame pericárdico. Grandes vasos mediastínicos de calibre normal. Origen común de tronco braquiocefálico derecho y AC común izquierda como variante. No se observa adenopatías mediastínicas, hiliares ni axilares. Pequeño linfonodo periesofágico de 6 mm. Nódulo tiroideo izquierdo, con realce heterogéneo de 18 mm. No se observa lesiones óseas destructivas en esqueleto torácico.
Impresión: Estudio sin evidencia de diseminación torácica de primario en etapificación. Nódulo tiroideo izquierdo, que se sugiere caracterizar con ecografía estimarse necesario.